Informe de TC de tórax
Hallazgos: Árbol tráqueo-bronquial principal permeable. Foco de condensación de límites mal definidos y opacidades en vidrio esmerilado en el segmento apicoposterior del LSI. Nódulos de 5 y 7 mm en el lóbulo medio. Enfisema paraseptal y bulas apicales mayores a izquierda de hasta 37 mm. Derrame pleural leve izquierdo. No se observan linfonodos mediastínicos aumentados de tamaño. Linfonodos hiliares izquierdos aumentados de tamaño hasta 11 mm. Corazón de tamaño normal. Grandes vasos mediastínicos de trayecto y calibre normales. Pequeña hernia diafragmática posterior derecha con contenido adiposo. En los cortes de abdomen superior se observa un nódulo suprarrenal izquierdo de 22 mm y quistes renales izquierdos de aspecto simple de hasta 38 mm.
Impresión: Foco de condensación en lóbulo superior izquierdo compatible con neumonia. Derrame pleural izquierdo leve. Nódulos pulmonares derechos de naturaleza indeterminada. Enfisema pulmonar y bulas apicales. Nódulo suprarrenal izquierdo de naturaleza indeterminada.